Informe de TC de tórax
Descripción de hallazgos: Vía aérea principal permeable. Múltiples nódulos pulmonares sólidos de distribución al azar en ambos campos pulmonares, los mayores de aproximadamente 16 mm. Engrosamiento nodular de septos interlobulillares y del intersticio axial peribroncovascular en el lóbulo inferior derecho. No se observa derrame pleural ni neumotórax. Grandes vasos mediastínicos de trayecto y calibre normal, con algunas placas de ateroma parcialmente calcificadas aórticas. Corazón de tamaño normal. Calcificaciones en arterias coronarias. Linfonodo para-traqueal derecho de 11 mm. Leve derrame pericárdico. En el lóbulo hepático izquierdo se identifica una imagen focal hipodensa de 12 mm. Aumento de volumen de la cabeza pancreática asociado a leve dilatación del conducto de Wirsung, con algunas calcificaciones en el parénquima y un área de menor densidad mal definida a este nivel. Acentuada escoliosis de la columna tóraco-lumbar de convexidad izquierda.
Impresión diagnóstica: Nódulos pulmonares bilaterales compatibles con implantes secundarios. Signos de linfangitis carcinomatosa derecha. Ateromatosis cálcica aortica y de arterias coronarias. Leve derrame pericárdico. Lesión focal hepática de naturaleza indeterminada. Probable lesión focal en la cabeza pancreática asociado a signos de atrofia distal y dilatación de conducto de Wirsung.